TC de tórax

Hallazgos:
Árbol tráqueo-bronquial principal de calibre normal. Pulmones sin imágenes de condensación ni nódulos. No se observa derrame pleural ni neumotórax. No se observa linfonodos mediastínicos aumentados de tamaño. Grandes vasos mediastínicos de trayecto y calibre normal. Corazón de tamaño normal. No se observa derrame pericárdico.

Impresión:
Examen sin hallazgos patológicos.